TC de tórax

Hallazgos:
Tráquea y bronquios principales permeables. Pequeños nódulos centroacinares subsolidos y leve enfisema paraseptal en ambos lóbulos superiores. Vasos mediastínicos de calibre conservado. Corazón de tamaño normal. Calcificaciones en arterias coronarias. No se observan linfonodos mediastínicos, hiliares ni parietales aumentados de tamaño. No se observa derrame pleural ni pericárdico. Estructura ósea sin hallazgos significativos. IMPRRESIÓN TOMOGRÁFICA. Leve enfisema pulmonar y bronquiolitis respiratoria. Ateromatosis coronaria.